Tomografía computada de tórax

Hallazgos:
Examen técnicamente adecuado, con buena opacificación de la arteria pulmonar y sus ramas. No se observan defectos de llene en el árbol arterial pulmonar compatibles con trombos. Tronco de la arteria pulmonar de 25 mm de diámetro. Cámaras cardiacas de tamaño conservado, con relación VD/VI < 1. No se identifica derrame pericárdico. Grandes vasos mediastínicos de trayecto y calibre normal. Ateromatosis calcificada de la aorta. Vía aérea principal permeable. Pulmones poco insuflados, sin imágenes de condensación. Enfisema paraseptal leve. Atelectasias subsgementarias basales izquierdas. Opacidades nodulares poligonales en lóbulo medio (imágenes198 y 212). No se identifica derrame pleural. No se observan linfonodos mediastínicos aumentados de tamaño. Secuelas de fracturas consolidadas del sexto, séptimo y noveno arcos costales derechos. Pequeñas imágenes hipodensas en algunos cuerpos vertebrales dorsales, no caracterizables en este estudio.

Impresión diagnóstica:
Examen sin evidencias de tromboembolismo pulmonar. Enfisema parseptal leve. Nódulos pulmonares derechos, indeterminados. Ateromatosis aórtica. Pequeñas lesiones hipodensas en cuerpos vertebrales dorsales, indeterminadas.